HALLAZGOS:
Examen técnicamente adecuado, con buena opacificación de la arteria pulmonar y sus ramas. No se observan defectos de llene en el árbol arterial pulmonar compatibles con trombos. Tronco de la arteria pulmonar mide 28 mm de diámetro. Cámaras cardiacas de tamaño conservado, con relación VD/VI < 1. Calcificaciones en las arterias coronarias. Grandes vasos mediastínicos trayecto calibre normales. Placas de ateroma cálcicas en vasos supraaórticos, arco aórtico y aorta descendente. No se observan adenopatía mediastínicas, hiliares ni axilares. Superficies pleurales y pericardio sin alteraciones. Árbol traqueo-bronquial principal permeable. Pulmones sin imágenes de condensación ni nódulos de carácter sospechosos. Tenues focos de opacidad en vidrio esmerilado en segmento anterior y apicoposterior del lóbulo superior izquierdo. Nódulos sólidos poligonales de 5 mm subpleural en lóbulo superior derecho (imagen 99) y otro adyacente a la cisura mayor derecha de 4 mm (imagen 162), con características de linfonodos intrapulmonares. Nódulos calcificados aislados de hasta 4 mm, benignos. Lesión quística de 25 mm en el segmento basal posterior del lóbulo inferior derecho. Leve retículo periférico de predominio en segmentos posteriores de ambos lóbulos inferiores y bronquielectasias por tracción, algo más abundantes en el segmento anteromedial del lóbulo inferior izquierdo. No se observan lesiones óseas traumáticas ni infiltrativas evidentes en el esqueleto torácico. Cambios degenerativos de la columna dorsal.

IMPRESIÓN:
Examen sin evidencias de tromboembolismo pulmonar. Tenues focos de vidrio esmerilado en lóbulo superior izquerdo , que pudieran ser de origen infeccioso inflamatorio. Retículo subpleural bibasal inespecífico y bronquiectasias. Ateromatosis aortocoronaria y de vasos supraaórticos.